Informe de TC de tórax
Hallazgos: Examen técnicamente adecuado, con adecuado contraste de la arteria pulmonar y sus ramas principales. No se identifican defectos de llene en el árbol arterial sugerentes de trombos. Corazón con adecuada relación del VD / VI. Extensas calcificaciones coronarias. Tronco de la arteria pulmonar de calibre aumentado, mide 33 mm. Pulmones poco insuflados. No han aparecido focos de condensación. Vía aérea principal permeable. Se ha retirado el tubo traqueal. Atelectasia parcial del lóbulo inferior derecho, que ha disminuido respecto a estudio previo. Escasas opacidades atelectásicas periféricas en lóbulo inferior izquierdo. Disminución del derrame pleural de forma bilateral, actualmente leve derecho y prácticamente se ha resuelto a izquierda. Pericardio sin derrame. Aorta torácica y vasos supraaórticos de calibre conservado, con placas ateromatosas. Adenopatías paracardíacas derechas sin cambios. Sonda enteral avanzada a abdomen. Catéter derecho de doble lumen con extremo distal en vena cava superior. Extremo distal de catéter de inserción periférica izquierdo en tronco venoso braquiocefálico derrecho. Resto del estudio sin nuevos hallazgos.
Impresión diagnóstica: Estudio sin evidencia de tromboembolismo pulmonar. Disminución del derrame pleural bilateral. Dilatación del tronco de la arteria pulmonar.